TC de tórax

Hallazgos:
Tráquea y bronquios permeables, de calibre normal. Engrosamiento bronquial bilateral. En el lóbulo superior derecho se observa engrosamiento bronquiolar asociado a numerosas pequeñas opacidades nodulares periféricas, centrolobulillares, y leve condensación subpleural. En el lóbulo inferior derecho también se observa leve engrosamiento bronquiolar y discreta condensación subpleural posterior. En el pulmón izquierdo se visualizan algunas opacidades nodulares tenues en vidrio esmerilado centrolobulillares y engrosamiento bronquiolar. Leve derrame pleural bilateral. Grandes vasos de trayecto normal. La aorta ascendente mide 36 mm y la aorta descendente 27 mm. El tronco de la arteria pulmonar principal mide 32 mm. Corazón de tamaño normal. Ateroesclerosis aórtica y de arterias coronarias. Linfonodos mediastínicos levemente aumentados de tamaño, los mayores de ellos ubicados paratraqueal derecho de 13 mm y subcarinal de 15 mm de diámetro menor. También se observa una adenopatía retrocrural y adenopatías abdominales superiores parcialmente visibles. En el riñón derecho se observan dos nódulos adyacentes de baja densidad que miden 2,8 y 3,7 cm de diámetro.

Impresión diagnóstica:
Hallazgos compatibles con bronquiolitis infecciosa. Leve derrame pleural bilateral. Adenopatías mediastínicas y abdominales. Leve aumento de calibre del tronco de la arteria pulmonar. Ateroesclerosis aórtica y de arterias coronarias. Nódulos renales derechos.